TC de tórax

Descripción de hallazgos:
Vía aérea principal permeable. No se observan focos de condensación. Los nódulos descritos en el lóbulo superior izquierdo de menos de 4 mm no muestran variaciones. No se observa derrame pleural. Grandes vasos mediastínicos de calibre conservado. Corazón de tamaño normal. Calcificaciones en arterias coronarias. Linfonodos mediastínicos de tamaño normal. Algunos linfonodos supraclaviculares y axilares izquierdos de hasta 14 mm, sin cambios.

Impresión:
Pequeños nódulos pulmonares izquierdos de naturaleza indeterminada, sin variaciones de tamaño. Ateromatosis cálcica de arterias coronarias.